Tomografía computada de tórax
Hallazgos: Se obtiene contraste adecuado de la arteria pulmonar y sus ramas. El tronco de la arteria pulmonar mide 3,6 cm. No identifico defectos de llene sugerentes de trombos. Parénquima pulmonar sin alteraciones. Aorta permeable. Árbol tráqueo-bronquial principal permeable. Algunas placas ateromatosas calcificadas en la pared aórtica. No se observan linfonodos mediastínicos aumentados de tamaño. Cardiomegalia. Calcificaciones en arterias coronarias.
Impresión: Examen negativo para TEP. Prominencia del tronco pulmonar. Cardiomegalia Ateromatosis cálcica aórtica y coronaria.